TC de tórax

Hallazgos:
Árbol traqueobronquial principal permeable. Múltiples focos de vidrio esmerilado y algunas condensaciones bilaterales, de distribución periféricas, que comprometen todos los lóbulos pulmonares, de predominio hacia las bases. No se observan nódulos pulmonares de aspecto sospechoso. Superficies pleurales y pericardio sin alteraciones. Corazón de tamaño normal. Mínima ateromatosis aórtica. Grandes vasos mediastínicos de trayecto de calibre normal. No se identifican linfonodos mediastínicos mayores de 10 mm. No se observan lesiones óseas de aspecto todo agresivo.

Impresión diagnóstica:
Múltiples focos en vidrio esmerilado y condensaciones bilaterales, con patrón típico para COVID. Leve ateromatosis aórtica.